Informe de TC de tórax

Descripción de hallazgos:
Vía aérea principal permeable. No se observa condensaciones ni nódulos pulmonares de aspecto sospechoso. Nódulo poligonal paracisural derecho, con aspecto de linfonodo intrapulmonar. Banda parenquimatosa periférica en segmento lateral del lóbulo medio. No se observa derrame pleural. Superficie pleural lisa. Grandes vasos mediastínicos de calibre normal. Corazón de tamaño normal. No se observa adenopatías mediastínicas o hiliares. Dos nódulos sólidos mal definidos en la región mamaria izquierda, de aproximadamente 26 mm, asociados a engrosamiento y retracción del plano cutáneo y linfonodos axilares ipsilaterales de hasta 13 mm, los que presentan aumento de la densidad del tejido adiposo circundante. Compromiso esclerótico del primer arco costal izquierdo. También hay algunas imágenes nodulares escleróticas en los cuerpos vertebrales. Leve disminución de altura anterior de algunos cuerpos vertebrales dorsales medios.

Impresión:
Nódulo mamario izquierdo de aspecto neoplásico, asociado a pequeñas adenopatías axilares ipsilaterales. Compromiso esclerótico costal izquierdo, pudiera ser de origen secundario.